TC DE TÓRAX

HALLAZGOS:
Cambios post quirúrgico de reemplazo valvular aórtico y prótesis tubular de aorta torácica ascendente. No se identifican aneurismas ni signos de extravasación del medio contraste periaórtico ni periprotésico. Cambios postquirúrgicos en aorta torácica ascendente, con imagen residual del sitio de canulación. Flap de disección residual desde el cayado aórtico proximal, distal a la prótesis tubular, y que se extiende hacia la aorta toracoabdominal, con lumen falso y verdadero permeables en toda su extensión visible. El diámetro mayor a nivel de sus segmentos comprometidos es de 29 mm en el cayado y 26 mm en la aorta descendente, los cuales que no han variado respecto del control previo. El rasgo compromete el tronco arterioso braquiocefálico, la arteria subclavia derecha, la carótida común izquierda en toda su extensión evaluable y la arteria subclavia izquierda hasta el origen de la arteria vertebral ipsilateral. El flap de disección que se extiende hacia la arteria carótida común derecha, determina oclusión - suboclusión, observando menor densidad de contraste en su trayecto cervical. Origen de la arteria vertebral derecha, aparentemente del lumen verdadero. Re-implante de troncos coronarios, con origen en aorta ascendente, observándose permeables en sus tercios proximales evaluables. Calcificaciones en coronarias nativas. Ramas de la aorta abdominal visualizadas, permeables. Tronco celíaco, arterias mesentérica superior y renal derecha permeables, con origen a partir del lumen verdadero. La arteria renal izquierda se observa permeable, con origen tanto del lumen verdadero y falso, insinuándose el rasgo de disección en ostium. En segmentos evaluables del territorio de la arteria pulmonar, no se identifican defectos de llene. No se observa derrame pleural. Escaso líquido pericárdico. Tráquea y bronquios principales permeables. No se identifica foco de condensación ni nódulos pulmonares mayores 5 mm. Banda atelectásica subsegmentaria en lóbulo inferior izquierdo. Corazón de tamaño normal. Cambios postquirúrgicos en mediastino anterior, no identificando colecciones ni neumomediastino. Electrodos epipericárdicos. Suturas de esternotomía en línea media, con consolidación parcial esternal. No se observan adenopatías mediastínicas. No se identifican lesiones óseas destructivas evidentes en esqueleto torácico.

IMPRESIÓN DIAGNÓSTICA:
Disección aórtica tipo A operada con tubo valvulado, sin cambios significativos en segmentos evaluables. Rasgo de disección residual de aorta toracoabdominal, con lumen falso y verdadero permeables. Compromiso de los tronco vasculares supraaórticos, con signos de estenosis de la carótida común derecha, sin cambios significativos.